TC de tórax
Antecedentes clínicos: Obs fibrosis pulmonar secundaria a inmunodeficiencia común variable. Se compara con tomografía del año 2016.
Hallazgos: Tráquea y bronquios permeables. Persiste un reticulado subpleural basal bilateral con algunas bronquiectasias por tracción, no evolutivo, sin cambios significativos al comparar con estudio previo. No se observa panalización. No han aparecido focos de condensación o nódulos sospechosos. Granulomas calcificados. Superficies pleurales normales. Aorta torácica y arteria pulmonar de calibre conservado. Placas de ateroma en la pared aórtica y arterias coronarias. Corazón de tamaño normal. Estructura ósea sin lesiones destructivas o infiltrativas.
Impresión diagnóstica: Reticulado subpleural de predominio basal bilateral sin cambios significativos al comparar con estudio previo.